Hallazgos:
Árbol traqueobronquial principal permeable. No se observa focos de condensación. Se ha resuelto el foco de condensación del lóbulo superior derecho. Han aparecido pequeñas opacidades nodulares mal definidas en el segmento apical del lóbulo inferior derecho de aspecto inflamatorio. Bronquiectasias cilíndricas asociado a densidades lineales en el lóbulo inferior derecho. Calcificación intrabronquial. Nódulo pulmonar en el lóbulo superior derecho de 5 mm (imagen 82). Otro nódulo de 4 mm en el mismo lóbulo ( imagen 148) Leve enfisema paraseptal en los lóbulos superiores. Superficies pleurales y pericardio sin alteraciones. Corazón de tamaño normal. Grandes vasos de trayecto y calibre normales. Ateromatosis cálcica en el arco aórtico. No se observa linfonodos mediastínicos aumentados de tamaño. Esqueleto torácico sin lesiones traumáticas ni destructivas. Reservorio de quimioterapia en la región pectoral derecha con extremo distal en vena cava superior.

Impresión:
Resolución del foco de condensación del lóbulo superior derecho. Aparición de pequeñas opacidades nodulares en el lóbulo inferior derecho de aspecto inflamatorio. Nódulos pulmonares derechos pequeños de naturaleza indeterminada. Bronquiectasias cilíndricas asociada densidad lineal en el lóbulo inferior derecho, de aspecto cicatricial. Leve enfisema pulmonar.